HALLAZGOS:
Examen técnicamente adecuado, con buena opacificación de la arteria pulmonar y sus ramas. No se observan defectos de llene en el árbol arterial pulmonar compatibles con trombos. Tronco de la arteria pulmonar de 30 mm de diámetro. Cámaras cardiacas de tamaño conservado, con relación VD/VI < 1. Restantes grandes vasos mediastínicos permeables. Numerosos linfonodos en mediastino aumentado de tamaño; paratraqueales superiores e inferiores derechos, subaórticos y retrotraqueales de hasta 13 mm, hiliares derechos de hasta 13 mm, subcarinales de hasta 15 mm y retrocrurales de hasta 17 mm. Linfonodos cervicales inferiores bilaterales de hasta 13 mm. Superficies pleurales sin alteraciones. Engrosamiento pericárdico de densidad líquida, probablemente por derrame. Árbol traqueo-bronquial principal permeable. Secreciones en tráquea Pulmones sin imágenes de condensación. Nódulo pulmonar sólido y de contornos irregulares de hasta 17 mm en segmento apical de lóbulo superior derecho. Pequeño nódulo calcificado en segmento anterior del lóbulo superior izquierdo. No se observan otros nódulos pulmonares mayores 5 mm. Leve enfisema paraseptal y centroacinar de predominio en lóbulos superiores. Esqueleto torácico sin lesiones infiltrativas evidentes. En segmentos visibles del abdomen se identifican adenopatías mesentéricas y en hilio hepático de hasta 16 mm.

IMPRESIÓN:
Examen sin evidencias de tromboembolismo pulmonar. Leve enfisema pulmonar. Nódulo pulmonar derecho de aspecto sospechoso dado antecedentes. Imprescindible comparar con estudios previos. Numerosas adenopatías mediastínicas, hiliares derechas, retrocrurales, cervicales inferiores y mesentéricas. Leve derrame pericárdico.